Informe de TC de tórax
Descripción de hallazgos: Se obtuvo adecuada representación del territorio arterial pulmonar, con la inyección de contraste endovenoso. Se obtuvo adecuada representación del territorio de la arteria pulmonar con la inyección de contraste endovenoso. El tronco de la arteria pulmonar mide 3.3 cm, se demuestra adecuada permeabilidad hasta el nivel subsegmentario, sin evidencias de tromboembolismo. No observo ramas ocluidas ni estenóticas. Tráquea y bronquios principales permeables. Tenue opacidad reticular de predominio periférico, en lóbulos superiores y algunos micro nódulos, de distribución perilinfática, predominando el lóbulo superior izquierdo, no hay evidencias de panalización. Corazón de tamaño normal, septo interauricular de aspecto aneurismático. Marcapaso con electrodos intracavitarios a nivel de la orejuela y la región del tracto de salida del ventrículo derecho. No hay dilatación del ventrículo derecho. No hay derrame pericárdico. Los cortes abdominales muestran una calcificación en la región perihepática izquierda.
Impresión: Sin evidencias de tromboembolismo. Signos de hipertensión pulmonar. Discreto compromiso pulmonar difuso, con un patrón intersticial asociado a micronódulos, entre otras posibilidades diagnósticas plantea sarcoidosis, neumoconiosis, se sugiere correlacionar con antecedentes clínicos.